Informe de TC de tórax
Hallazgos: Árbol traqueo- bronquial principal permeable. Secreciones a nivel de la tráquea distal. Divertículos en el aspecto posterolateral derecho de hasta 6 mm. Bronquiectasias cilíndricas asociado a engrosamiento de las paredes bronquiales y extensa impactación mucosa, hacia los lóbulos inferiores. Opacidad retráctil apical derecha, asociado a bronquiectasias cilíndricas y calcificaciones, de aspecto cicatricial. Cambios cicatriciales apicales izquierdos. Múltiples nódulos centrolobulillares con patrón de árbol en brote, de predominio en lóbulos inferiores, asociado a focos de condensación en el lóbulo inferior derecho. Con respecto a estudio precedente disponible hay significativa regresión de opacidades de relleno alveolar. No observo lesiones pulmonares cavitarias ni nuevo foco de condensación. Escaso enfisema centrolobulillar en lóbulos superiores. Dilatación aneurismática de la raíz aórtica, aorta ascendente y arco aortico, el cual alcanza un diametro maximo de hasta 54 mm a nivel de la aorta ascendente. Ateromatosis cálcica en el arco aórtico, aorta descendente y vasos supraaórticos. Tronco de la pulmonar de calibre normal. Corazón de tamaño normal. No se observa derrame pericárdico. No se observa derrame pleural. No se observa linfonodos mediastínicos aumentados de tamaño. Esqueleto torácico sin lesiones traumáticas ni destructivas. Acentuada dilatación difusa del esófago.
Impresión: Bronquiectasias y fenómenos de impactación mucosa bronquial de franco predominio en lóbulos inferiores, como primera posibilidad sugiere fenómenos aspirativos. Acentuada dilatación del esófago concordante con trastorno motor. No observo lesiones pulmonares características de infección tuberculosa activa. Secuelas parenquimatosa retráctiles de predominio en lóbulo medio, y lóbulo superior derecho. Escaso enfisema. Dilatación aneurismática de la aorta ascendente.